Informe de TC de tórax

Hallazgos:
Árbol traqueo- bronquial principal permeable. Engrosamiento de las paredes bronquiales en el lóbulo inferior izquierdo. Focos de condensación bilaterales, que compromete los segmentos posteriores de los lóbulos superiores. Opacidad nodular ovalada paracisural izquierda de 10 mm (imagen 159), que puede corresponder a un linfonodo. Engrosamiento septal liso bilateral de predominio en lóbulos superiores. Leve derrame pleural derecho. No se observa derrame pericárdico. Corazón de tamaño normal. Calcificación de arterias coronarias. Grandes vasos mediastínicos de trayecto y calibre normales. Catéter venoso yugular derecho con extremo distal en vena cava superior. No se observa adenopatías mediastínicas. Esqueleto torácico sin lesiones traumáticas ni destructivas. En las imágenes de abdomen superior se observa disminución difusa de la densidad del hígado.

Impresión:
Compatible con neumonía multifocal. Signos de edema pulmonar. Leve derrame pleural derecho. Ateromatosis cálcica coronaria. Esteatosis hepática difusa.